Informe de TC de tórax
Descripción de hallazgos: Examen técnicamente limitado por artefacto de movimiento, logra adecuada opacificación de la arteria pulmonar y sus ramas. No se observan defectos de llene en el árbol arterial pulmonar compatibles con trombos. Tronco de la arteria pulmonar de 29 mm de diámetro. Cámaras cardiacas de tamaño conservado, con relación VD/VI < 1. Tráquea y bronquios principales permeables. Pulmones poco insuflados lo que limita la evaluación del parénquima. Destaca engrosamiento septal mayor hacia las bases y engrosamiento del intersticio peribroncovascular y áreas de densidad en vidrio esmerilado parcheadas. No se observan imágenes de consolidación. Se observan dos imágenes nodulares espiculadas de 9 y 12 mm en el segmento superior del lóbulo superior derecho. La aorta torácica de calibre normal, con calcificaciones parietales. Calcificación de los tres vasos coronarios. Severa calcificación de válvula mitral y leve calcificación valvular aórtica. Corazón aumentado de tamaño. Leve derrame pleural derecho con componente intracisural. Ganglios mediastínicos de tamaño aumentado en ubicación paratraqueal y subcarinal. Imagen de posible nódulo tiroideo izquierdo.
Impresión: Examen sin evidencias de tromboembolía pulmonar. Signos de edema pulmonar intersticial. Nódulos espiculados en lóbulo inferior derecho, de aspecto sospechoso. Leve derrame pleural derecho. Cardiomegalia. Adenopatías mediastínicas. Ateromatosis aortocoronaria. Posible nódulo tiroideo izqueirdo, se sugiere evaluar dirigidamente.